Informe de TC de tórax
Hallazgos: Traquea y bronquios principales permeables. Pulmones regularmente insuflados. Banda fibrosa pleuro - parenquimatosa biapical mayor a derecha. Tenues opacidades centro - lobulillares en árbol en brote en el segmento apical del lóbulo superior derecho e inferior de la língula, además de algunas opacidades periféricas en el lóbulo medio. Finas bandas atelectásicas en ambos lóbulos inferiores. Corazón de tamaño normal, aunque con crecimiento de la aurícula izquierda. Mínimo derrame pericárdico. Adenopatías mediastínicas. El esófago torácico levemente dilatado.
Impresión: Signos de trastorno motor esofágico. Focos de bronquiolitis bilaterales. Secuela retráctil pleuro - parenquimatosa biapical. Ateromatosis cálcica aorto - coronaria.